Hallazgos:
Arbol traqueo-bronquial principal permeable, con bronquiectasias cilíndricas y varicosas bilaterales. Múltiples imágenes quísticas circunscritas de diferente tamaño principalmente ubicadas en las regiones basales de ambos pulmones, con un quiste de mayor tamaño que mide 56 mm ubicado en el segmento ántero-medial del lóbulo inferior izquierdo, sin cambios respecto al examen anterior. Persisten bandas atelectásicas en ambos lóbulos inferiores y lóbulo medio de iguales características que el examen anterior. Tenue opacidad en vidrio esmerilado pulmonar bilateral asociada a las formaciones quísticas. Nódulos pulmonares bilaterales algunos calcificados el de mayor tamaño ubicado en el segmento basal posterior del lóbulo inferior derecho que mide 25 mm, todos impresionan de similar tamaño y características morfológicas que el examen anterior. Sutura en la periferia del lóbulo inferior derecho. Superficies pleurales y pericardio sin alteraciones. Corazón de tamaño normal. Grandes vasos mediastínicos de calibre y trayecto conservado. No se observan linfonodos mediastínicos aumentados de tamaño. Cambios post quirúrgicos del esófago inferior. Reservorio de quimioterapia en el tejido subcutáneo suprapectoral izquierdo y catéter con su extremo distal en vena cava superior. Esqueleto torácico sin lesiones traumáticas ni destructivas.

Impresión:
Nódulos pulmonares parcialmente calcificados sin cambios respecto al examen anterior. Enfermedad pulmonar difusa y quística, con vidrio esmerilado y bronquiectasias que impresionan sin variaciones.